Tomografía computada de tórax
Hallazgos: Vía aérea principal permeable. No se observa focos de condensación ni nódulos pulmonares. Pequeña calcificación en el lóbulo superior derecho, benigna. No se observa derrame pleural. Grandes vasos mediastínicos de calibre conservado. Corazón de tamaño normal, no se observa derrame pericárdico. No se identifican adenopatías. Pequeños linfonodos calcificados hiliares y mediastínicos derechos. Sin lesiones óseas de aspecto agresivo.
Impresión: Sin evidencias de diseminación torácica.